Informe de TC de tórax

Hallazgos:
Vía aérea principal permeable. No se identifican focos de condensación, derrame pleural ni neumotórax. Opacidades lineales en banda de aspecto atelectásico en ambas bases pulmonares. Se identifican algunos nódulos sólidos de morfología poligonal de hasta 7 mm, con aspecto de linfonodos intrapulmonares, el mayor de ellos en el segmento superior del lóbulo inferior derecho (Imagen 183). Algunos nódulos calcificados menores de 3 mm, benignos. Corazón de tamaño normal. No se identifica derrame pericárdico. Grandes vasos mediastínicos de trayecto y calibre normales. No se identifican adenopatías mediastínicas. Leve aumento de densidad del tejido adiposo del mediastino prevascular superior, posiblemente por edema. Fracturas no desplazadas de arcos costales anteriores izquierdos del 2º al 5°, cercanas a la unión costocondral, la del tercer arco levemente angulada y leve edema de partes blandas adyacentes al 10º cartílago costal izquierdo. No se identifica lesiones óseas destructivas. Cambios postquirúrgicos de gastrectomía parcial asociado hernia hiatal.

Impresión diagnóstica:
Hernia hiatal.